Tomografía computada de tórax
Hallazgos: Persisten los extensos focos de condensación bilaterales multifocales, algunos de configuración nodular y otros con formaciones quísticas en su espesor, de similar cuantía. La lesión target del lobulo inferior derecho mide 15,2 mm, la lesión target del lobulo superior derecho mide 15,2 mm y la lesión target del lobulo inferior izquierdo mide 28,7 mm Las estructuras vasculares mediastínicas no presentan alteraciones. En mediastino se observan algunos linfonodos paratraqueales bilaterales menores de 10 mm de diámetro de leve menor cuantía. Cámaras cardiacas de tamaño normal. No se observa derrame pericárdico. No se observa derrame pleural.
Impresión: Hallazgos compatibles con neoplasia pulmonar multifocal.